Informe de TC de tórax
Descripción de hallazgos: Adecuado contraste de la arteria pulmonar y sus ramas principales. No se observa defectos de llene tipo agudo ni crónico que sugieran trombos. Tronco de la arteria pulmonar aumentado de calibre, mide 46 mm de diámetro (previamente 38 mm). Cámaras cardiacas derechas de tamaño aumentado, asociado a rectificación del septum interventricular y relación VD/VI >1. Pequeño jet de medio de contraste a través del septo interauricular de derecha a izquierda, mide aproximadamente 3 mm. Reflujo del medio de contraste a vena vaca inferior y venas suprahepáticas. Aorta torácica de calibre normal. Árbol traqueo-bronquial principal permeable. Pulmones sin imágenes de condensación ni nódulos sospechosos. Tenue patrón de atenuación en mosaico pulmonar bilateral, con disminución de las estructuras vasculares en las áreas hipodensas. No se observa linfonodos mediastínicos aumentados de tamaño. Superficies pleurales y pericardio sin alteraciones. Esqueleto torácico sin lesiones.
Impresión diagnóstica: Signos tomográficos de hipertensión pulmonar. Sin evidencias de tromboembolismo pulmonar. CIA tipo foramen oval.